Hallazgos:
Se logra adecuado contraste a nivel de arteria pulmonar y ramas segmentarias. No se observan defectos de llene sugerentes de trombos. Arteria pulmonar a nivel de la bifurcación de calibre normal, mide 24 mm de diámetro. Cámaras cardiacas de tamaño normal, sin desviación de septo y con relación VD/VI menor a 1. Árbol tráqueo-bronquial principal permeable. Grandes vasos mediastínicos de trayecto y calibre normal. Pulmones bien insuflados. Focos de condensación en ambos segmentos superiores y posteriores de los lóbulos inferiores, basal lateral del lóbulo inferior izquierdo, segmento anterior del lóbulo superior izquierdo y língula, rodeados de a áreas en vidrio esmerilado a este nivel. En el lóbulo superior derecho y lóbulo medio se observan opacidades mal definidas. No se observa derrame pleural. No se observa linfonodos mediastínicos aumentados de tamaño.

Impresión diagnóstica:
Examen sin evidencias para tromboembolismo pulmonar. Focos de condensación y áreas de vidrio esmerilado bilaterales, que pueden estar en el contexto de una neumonía multifocal como primera posibilidad. Controlar.